Informe de TC de tórax
Hallazgos: El árbol traqueo bronquial principal se observa permeable. Adenopatías subcarinales de aproximadamente 2.3 cm de diámetro. También se observa un linfonodo paratraqueal derecho de aproximadamente 1 cm de diámetro. Se observa una adenopatía adyacente a la vena cava inferior de aproximadamente 1 cm de diámetro. Las estructuras vasculares mediastínicas no presentan alteraciones salvo algunas placas calcificadas en las paredes aórticas. El árbol traqueo bronquial principal se observa permeable. Adenopatías hiliares derechas, de aproximadamente 2 cm de diámetro. En el lóbulo medio y lóbulo inferior derecho se observa abundantes septos engrosados. Derrame pleural bilateral laminar a derecha y de leve a moderada cuantía a izquierda.
Impresión: Considerando los antecedentes clínicos aportados, las alteraciones descritas en el pulmón derecho son compatibles con linfatitis carcinomatosa. Derrame pleural bilateral. Adenopatías hiliares y mediastínicas.